Tomografía computada de tórax

Descripción de hallazgos:
Árbol traqueo-bronquial principal permeable. Pulmones normalmente insuflados, no se observan imágenes de condensación pulmonar ni nódulos pulmonares sospechosos. Corazón de tamaño normal. Superficie pleural y pericárdica normal. Vena yugular interna derecha de diámetro disminuido, similar a estudio previo, posiblemente secuela de trombosis. Resto de los grandes vasos mediastínicos de tamaño y trayecto normales. Linfonodos mediastínicos menores de 10 mm, similar estudio previo. Espondilosis dorsal, resto del esqueleto torácico sin lesiones. Reservorio de quimioterapia en zona pectoral derecha con catéter venoso central en vena yugular interna derecha. Pequeña hernia hiatal por deslizamiento.

Impresión:
Estudio sin evidencias de recidiva de su enfermedad neoplásica.